Hallazgos:
Árbol traqueo bronquial principal permeable. No se observa focos de condensación. Nódulos pulmonares sólidos bilaterales, el de mayor tamaño de 8 mm ubicado en el segmento lateral del lóbulo medio (imagen 181). Nódulo subsólido poco definidos de 7 mm en el segmento apicoposterior de lóbulo superior izquierdo (imagen 58). En el segmento basal lateral del LID se observa un nódulo de 10 mm con calcificaciones (imagen 217), de aspecto benigno. Mínimo retículo subpleural en el lóbulo medio No se observa derrame pleural. Corazón de tamaño conservado. No se observa derrame pericárdico. Grandes vasos mediastínicos de calibre y trayecto conservados. Placas calcificadas aórticas. Dilatación de venas intercostales, de aspecto congestivo. Adenopatías paratraqueales inferiores derechas confluentes que forman un conglomerado de aproximadamente 40 x 30 mm, que comprime la vena cava superior, la que se encuentra permeable. Adenopatía hiliar derecha de 17 mm. No se observa lesiones óseas traumáticas ni infiltrativas evidentes. Deformidad de la caja torácica por acentuada escoliosis dorsal superior de convexidad izquierda.

Impresión:
Nódulos pulmonares bilaterales y adenopatías mediastínicas e hilar derecha, compatibles con implantes secundarios. Ateromatosis aórtica.